Informe de TC de tórax
Hallazgos: El árbol traqueo-bronquial principal permeable. Engrosamiento de las paredes bronquiales y secreciones asociado a opacidades nodulares centrolobulillares y peribronquiales de predominio en las regiones medias y superiores. En el lóbulo superior derecho los nódulos presentan morfología de árbol en brote. No se observa focos de condensación ni nódulos de carácter sospechoso. Leve aumento atenuación en vidrio esmerilado basal. Nódulos poligonales de hasta 3 mm adyacentes a la cisura mayor derecha (imagen 140 y 146), que impresionan linfonodos. Nódulo de 3 mm en el segmento basal posterior del lóbulo inferior derecho (imagen 177). Pequeño nódulo de 3 mm en el segmento basal lateral del lóbulo inferior izquierdo (imagen 137). Atelectasias subsegmentarias en la língula y ambos lóbulos inferiores. Pequeños granulomas calcificados bilaterales. Superficies pleurales en pericardio sin alteraciones. Corazón levemente aumentado de tamaño. Grandes vasos mediastínicos de calibre y trayecto normales. Placas de ateroma calcificadas en el arco aórtico. Linfonodo paratraqueal superior izquierdo levemente aumentado de tamaño. Esqueleto torácico sin lesiones traumáticas ni infiltrativas evidentes. Algunos linfonodos axilares prominentes, menores de 10 mm.
Impresión diagnóstica: Adenopatía paratraqueal superior izquierda. Hallazgos compatibles con un compromiso inflamatorio-infeccioso bronquial y peribronquial de predominio basal bilateral. Pequeños nódulos pulmonares inespecíficos. Ateromatosis aórtica.